Informe de TC de tórax

Hallazgos:
Árbol tráqueo bronquial principal permeable. No observo focos de condensación. Moderado enfisema paraseptal y centro acinar bilateral de predominio en lóbulos superiores. Se observa un nódulo de 8 mm. en el segmento lateral del lóbulo medio (imagen 205), de naturaleza indeterminada. No observo derrame pleural. Corazón de tamaño normal. Pericardio sin alteraciones. Aorta ascendente levemente aumentada de calibre, mide 41 mm. Arteria pulmonar de calibre normal. Placas calcificadas aórticas y de arterias coronarias. No observo linfonodos mediastínicos aumentados de tamaño. Esqueleto torácico sin lesiones traumáticas ni infiltrativas evidentes.

Impresión diagnóstica:
Enfisema paraseptal y centro acinar. Nódulo pulmonar derecho, de naturaleza indeterminada. Ateromatosis aórtica y de arterias coronarias. Leve aumento de calibre de la aorta ascendente